TC de tórax

Hallazgos:
Densidades reticulares intralobulillares de distribución periférica comprometiendo ambos pulmones con cierto predominio de las bases. Se asocia a bronquiolectasias por tracción y algunas formaciones aéreas que impresionan corresponder a panalización y áreas de enfisema paraseptal asociadas. Pequeños nodulos calcificados de aspecto residual. El tronco de la arteria pulmonar se observa discretamente dilatada 3,2 cm). En mediastino medio se observa algunos linfonodos paratraqueales discretamente aumentados de tamaño. Cámaras cardiacas de tamaño normal. No se observa derrame pericárdico. Discreta dilatación del esófago distal.

Impresión:
Enfermedad pulmonar difusa con elementos de fibrosis, compatible con patrón UIP.